TOMOGRAFÍA COMPUTADA DE TÓRAX

DESCRIPCIÓN DE HALLAZGOS:
Árbol traqueobronquial principal permeable. Pulmones moderadamente hiperinsuflados, presentando enfisema centrolobulillar y paraseptal de predominio lóbulos superiores, asociado a de escasa opacidad de aspecto intersticial en el lóbulo inferior derecho. Opacidad de relleno alveolar mal delimitada y vidrio esmerilado en segmento anterior del lóbulo superior derecho, de aspecto inflamatorio - Infeccioso. Leve dilatación cilíndrica de los bronquios segmentarios y distales en ambos lóbulos superiores, lóbulo medio y língula. No observo derrame pleural. Corazón y grandes vasos mediastino de calibre y trayecto normal, leve calcificación aortocoronaria.

IMPRESIÓN:
Aspecto de un foco neumónico en el lóbulo superior derecho. Moderado enfisema pulmonar, asociado a dilataciones bronquiectásicas.